TC de tórax

Hallazgos:
Traquea permeable Múltiples nódulos sólidos bilaterales, algunos con centro necrótico; los de mayor tamaño ubicados en el segmento medial del LM, de 58 mm (IM 77) y el segmento apical del LSI de 24 mm (IM 43), ambos de mayor tamaño respecto a examen anterior. El nódulo del lóbulo medio amputa el bronquio segmentario medial, condicionando atelectasia subsegmentaria del parénquima pulmonar distal. Los nódulos restantes se ubican en el segmento inferior de língula y en segmentos basales del LII, algunos de estos nódulos ubicados en língula contactan estrechamente la pleura, no pudiéndose descartar compromiso subyacente de esta. Corazón de tamaño normal. Pericardio sin alteraciones. Grandes vasos mediastínicos de trayecto y calibre normales. El tronco de la arteria pulmonar mide 20 mm, la raíz de la aorta mide 30 mm. No se observan linfonodos mediastínicos aumentados de tamaño. Esqueleto torácico sin lesiones.

Impresión:
Masa y nódulos y pulmonares compatibles con metástasis, de mayor tamaño que en estudio previo.